Tomografía computada de tórax

Hallazgos:
La aorta ascendente mide : Plano valvular 2.8 cm., senos de Valsalva 3.6 cm., unión sino-tubular 3.2 cm. y aorta ascendente 3.3 cm. Flap de disección que se inicia en el istmo aórtico, y se extiende hasta ambas ilíacas primitivas, que determina la presencia de un lumen falso parcialmente trombosado, con mayor trombosis en el segmento torácico, y mayoritariamente permeable en el segmento abdominal. En el presente estudio no se logra demostrar con certeza un sitio de comunicación inter-lumen proximal, solo visualizando comunicaciones puntiformes en la aorta abdominal. El diámetro máximo de la aorta disecada corresponde a aproximadamente 4.3 cm. a nivel de aurícula izquierda (incluyendo lumen falso y verdadero). No se encontró evidencia de hematoma mural actual, solo un leve engrosamiento de la pared lateral derecha, hipodenso, que más bien parece corresponder a cambios ateromatosos, tampoco se observa flap de disección en la raíz aórtica ni en el arco. El arco aórtico de calibre normal con un origen ampliamente permeable en los troncos supraaórticos los que no muestran una evidencia de disección, como variante anatómica el arco aórtico es alto. Hay una pequeña úlcera anterior del arco aórtico, que mide aproximadamente 9 mm. y tiene una profundidad de 3 mm. El tronco celíaco y arteria mesenterio superior, al igual que ambas arterias renales se originan del lumen verdadero y no presentan disección. La arteria mesentérica inferior se origina en el lumen verdadero, pero presenta un engrosamiento parietal compatible con complejo hematoma-disección. No se observa evidencia de isquemia visceral esplénica ni hepática. Los riñones de forma, tamaño y grosor parenquimatoso normal, no muestran áreas de isquemia. Asas intestinales de calibre normal. No se observa derrame pericárdico, hay un derrame pleural bilateral de leve cuantía.

Impresión:
Disección aórtica tipo B, sin evidencias de hematoma ni disección de aorta ascendente. Pequeña úlcera del arco aórtico hacia anterior.